Tomografía computada de tórax
Antecedentes clínicos: Dolor pleurítico a izquierda. Derrame pleural moderado. Descartar tromboembolismo pulmonar. No se cuenta con estudios previos.
Hallazgos: Se obtiene adecuada opacificación de la arteria pulmonar y sus ramas principales, no identificando defectos de llene sugerentes de tromboembolismo pulmonar. Corazón de tamaño normal, con adecuada relación de las cámaras ventriculares (VD / VI menor de 1). Calcificaciones en el plano del anillo mitral. Tronco de la arteria pulmonar de 26 mm. Moderado derrame pleural izquierdo, con signos que sugieren loculación. El lóculo de mayor tamaño se ubica en el aspecto lateral, con un espesor máximo de 30 mm. También se aprecia un pequeño componente intracisural. Pericardio fino, sin derrame. Resto de grandes vasos mediastínicos de calibre y trayecto conservado, con placas ateromatosas mixtas aorta y troncos supraaórticos. Vía aérea central principal permeable. Imagen de consolidación parcial del lóbulo inferior izquierdo, con realce homogéneo, posiblemente atelectásica. El resto del campo pulmonar izquierdo muestra algunas bandas atelectásicas. No observo nódulos pulmonares sospechosos. Leve enfisema paraseptal bilateral de predominio en regiones apicales. Adenopatías hiliares bilaterales hasta 11 mm y otras periesofágicas inferiores de hasta 10 mm. Lesión lítica en el cuarto cuerpo vertebral dorsal, no caracterizable en este estudio. Cálculos calcificados en la vesícula.
Impresión: Estudio sin evidencia de tromboembolismo pulmonar. Moderado derrame pleural izquierdo, con signos de loculación. Consolidación parcial de aspecto atelectásico de lóbulo inferior izquierdo. Leve enfisema pulmonar. Ateromatosis aórtica y supra aórtica. Adenopatías hiliares bilaterales y periesofágicas inferiores. Lesión lítica en cuerpo vertebral, indeterminada. Colelitiasis.